TC de tórax
Descripción de hallazgos: Adecuada opacificación de la arteria pulmonar y de sus ramas, sin identificar defectos de llenado. Tronco pulmonar mide 31 mm de diámetro. Corazón de tamaño normal. Tenues calcificaciones coronarias. Pericardio fino. Aorta torácica de calibre normal, con placas ateromatosas calcificadas. Marcado ascenso de la cúpula frénica derecha. Tráquea y bronquios principales permeables. Quistes pulmonares de pared fina, de distribución difusa, de entre 3 mm a 18 mm. Bandas atelectásicas en los lóbulos inferiores. Nódulos sólidos pequeños de 3 mm en el segmento anterior del LSD (128), de 4 mm y 6 mm en el segmento basal lateral del lóbulo medio (imagen 158) y en la língula (imagen 186), respectivamente. No se observa focos de condensación. No se observa derrame pleural. Adenopatía paratraqueal inferior derecha, de 11 mm. Esqueleto tóracico torácico sin lesiones traumáticas ni destructivas.
Impresión diagnóstica: Sin evidencia de tromboembolismo pulmonar. Dilatación de la arteria pulmonar. Nódulos pulmonares bilaterales. Se sugiere control en 12 meses. Enfermedad pulmonar quística. Considerar neumonía intersticial linfocítica entre los diagnósticos diferenciales. Pequeña adenopatía paratraqueal derecha. Ateromatosis aortocoronaria. Ascenso diafragmático derecho.